Informe de TC de tórax

Descripción de hallazgos:
Árbol tráqueo-bronquial principal permeable. Grandes vasos mediastínicos de trayecto y calibre normal. Pulmones bien insuflados. Presenta áreas de aumento de densidad periféricas y peribroncovascular, mayor hacia segmentos basales bilaterales y en el lóbulo medio, asociado a bronquiolectasias por tracción y zonas de retículo. No se observa panal de abeja. Quiste pulmonar en lóbulo medio de 20 mm. No se observa derrame pleural. Linfonodos mediastínicos hasta 1 cm de diámetro menor. Corazón de tamaño normal. Cambios degenerativos en columna dorsal, con osteofitosis y nódulos de Schmorl. Focos de exostosis en cuerpo de C9.

Impresión:
Enfermedad pulmonar intersticial difusa, con algunas características de Neumonía organizada, asociado a elementos fibróticos.